Informe de TC de tórax
Antecedentes clínicos de daño hepático crónico descompensado. Hallazgos Tráquea y bronquios de calibre normal, permeables. Banda atelectásica subsegmentarias en segmentos basales de ambos lóbulos inferiores, mayor a derecha. Nódulo periférico sólido de 5 mm en segmento apicoposterior de lóbulo superior izquierdo, adyacente al cayado aórtico (imagen 119) No se identifican otras lesiones nodulares pulmonares ni áreas de condensación. No hay evidencias de derrame pleural. Corazón de tamaño normal. Hipodensidad subendocárdica inespecífica en este estudio no dirigido. Arteria pulmonar de calibre conservado. Aorta calibre normal, con placas de ateroma calcificadas en el cayado. No se identifican adenopatías en el mediastino. Hernia de hiato por deslizamiento. Múltiples varices periesofágicas. No se identifican lesiones óseas. Cambios degenerativos de columna dorsal. Hemangioma en cuerpo vertebral de T3.
Impresión: Bandas atelectásicas subsegmentarias bilaterales, mayor a derecha. Nódulo indeterminado en el lóbulo superior izquierdo. Varices periesofágicas. Pequeña hernia del hiato. Ateromatosis aórtica.